TOMOGRAFÍA COMPUTADA DE TÓRAX
HALLAZGOS: Numerosas lesiones pulmonares nodulares de distintos tamaños y distribuidas en forma al azar. Los mayores alcanzan diámetros de 4 cm de diámetro. Derrame pleural bilateral, de moderada cuantía a derecha y laminar a izquierda. Adenopatías mediastínicas paratraqueales superiores e inferiores derechas, aortopulmonares y subcarinales. También se observa adenopatías hiliares bilaterales. Masa en la glándula mamaria derecha de 6,5 cm de diámetro en el eje mayor. Adenopatías axilares derechas, confluentes, alcanzando un diámetro aproximado de 7,4 cm. No se observa lesiones líticas o blásticas en el esqueleto visible. Numerosos nódulos subcutáneos, los mayores de aproximadamente 12 a 13 mm de diámetro. Cámaras cardíacas de tamaño normal. No observo derrame pericárdico. Pequeño nódulo hipodenso en el lóbulo tiroideo izquierdo de aproximadamente 8 mm de diámetro.
IMPRESIÓN DIAGNÓSTICA: Ca de mama metastásico. No se observa evidencias de metástasis óseas con este método.